Informe de TC de tórax

Antecedentes: Vía aérea permeable y de calibre normal. Pequeño traqueocele posterolateral derecho. No se observa condensaciones ni nódulos pulmonares, tampoco derrame pleural. No se observa neumotórax ni neumomediastino. Corazón de tamaño normal, sin derrame pericárdico. Grandes vasos mediastínicos permeables y de calibre normal. Finas calcificaciones parietales aórticas. Tiroides aumentada de tamaño, a expensas de un gran nódulo heterogéneo izquierdo, que se extiende al mediastino superior. No se observa adenopatías ni lesiones óseas.

Impresión:
Bocio nodular endotorácico. Ateromatosis aórtica.